Hallazgos: Tráquea y bronquios principales permeables. Tubo endotraqueal con extremo a 41 mm de la carina. Focos de relleno alveolar y atelectasia parcial de los lóbulos inferiores y língula. No se observa derrame pleural ni neumotórax. Aorta permeable, elongada y con placas de ateroma parietales calcificadas y en troncos supraaórticos. El tronco de la arteria pulmonar mide 36 mm. Corazón de tamaño conservado. Calcificaciones en arterias coronarias. Leve cantidad de líquido pericárdico. Acentuada incurvación escoliótica de columna dorsal de convexidad derecha. Severa deformidad de la articulación glenohumeral izquierda. Material de osteosíntesis en húmero izquierdo.
Impresión: Focos de relleno alveolar y atelectasia en língula y lóbulos inferiores. Aumento de calibre de la arteria pulmonar, que pudiera traducir cierto grado de hipertensión pulmonar. Ateromatosis cálcica aórtica, de troncos supraaórticos y de arterias coronarias.